Informe de TC de tórax

Hallazgos:
Tubo traqueal a 26 mm de la carina. Vía aérea principal permeable. Ya no se observan los focos de condensación y vidrio esmerilado que comprometían algunos segmentos de los lóbulos superiores, así como se han resuelto gran parte de aquellos en lóbulos inferiores, persistiendo sólo algunas bandas parenquimatosas basales y pequeñas imágenes de consolidación periféricas en la base de ambos campos. No han aparecido nuevos focos de condensación. Grandes vasos mediastínicos de calibre conservado. Corazón de tamaño normal. No se identifica derrame pericárdico significativo. Líquido pleural laminar bibasal. Algunos linfonodos mediastínicos menores de hasta 10 mm paratraqueales e hiliares derechos. Calcificaciones hiliares izquierdas. Sonda enteral avanzada a estómago. Dos catéteres venosos centrales derechos con extremo distal en vena cava superior. Esqueleto torácico sin lesiones agresivas.

Impresión:
Franca resolución de los focos de condensación multifocales, actualmente limitado a las bases pulmonares. Resto del estudio sin cambios relevantes.